TOMOGRAFÍA COMPUTADA DE TÓRAX
HALLAZGOS: Árbol traqueobronquial principal permeable y de calibre normal. Enfisema paraseptal y centrolobulillar bilateral. Nódulo pulmonar de 9 mm en el segmento apical del lóbulo superior derecho, parcialmente calcificado. Pequeños nódulos pulmonares derechos completamente calcificados, de hasta 4 mm, de aspecto benigno. Finas bandas atelectásicas en la base pulmonar derecha. En la rama derecha de la arteria pulmonar se observa una imagen hipodensa central sugerente de trombo. Imágenes similares se observan en las ramas para los segmentos apical y anterior del lóbulo superior derecho y en la arteria interlobar, extendiéndose hasta las ramas basales. Corazón de tamaño normal. La relación ventrículo derecho-ventrículo izquierdo es menor a uno. No se observan trombos intracavitarios. Aorta de trayecto y calibre normal. No se observan linfonodos mediastínicos aumentados de tamaño. Hernia diafragmática posterior izquierda.
IMPRESIÓN: Los hallazgos descritos son compatibles con tromboembolismo pulmonar derecho, sin signos de sobrecarga ventricular. Pequeño nódulo pulmonar del lóbulo superior derecho de aspecto indeterminado. Enfisema pulmonar. Hernia diafragmática izquierda.